Hallazgos: Árbol traqueo bronquial principal permeable. Pequeño nódulo pulmonar en relación a la cisura menor, de 3 mm. Aorta de trayecto y calibre habitual. Corazón con aumento de tamaño del ventrículo izquierdo. La aorta ascendente mide 4.2 cm. El tronco de la arteria pulmonar mide 3.6 cm. Calcificaciones de la válvula aórtica. Aumento de tamaño de la glándula tiroides. En especial, en relación al aspecto inferior del lóbulo tiroídeo izquierdo se observa una masa de 53 mm, cuya densidad es menor al parénquima tiroídeo y que presenta una gruesa calcificación de 7 mm. y se extiende hacia inferior hasta las vecindades de la vena innominada. Calcificaciones del lóbulo tiroideo derecho la mayor de 18 mm y de aspecto nodular y la de menor tamaño de 9 mm. No se observan adenopatías mediastínicas.
Impresión diagnóstica: Bocio multinodular de predominio izquierdo con extensión al la región superior del mediastino. Pequeño nódulo pulmonar derecho, de naturaleza indeterminada. Signos de hipertensión pulmonar. Dilatacion de la aorta ascendente. Cardiomegalia a expensas del ventrículo izquierdo, con calcificaciones de la válvula aórtica.